Hallazgos: Árbol tráqueo bronquial principal permeable. Grandes vasos mediastínicos de trayecto y calibre normal. Pulmones insuflados sin imágenes de condensación ni nódulos. No se observan linfonodos mediastínicos aumentados de tamaño. No se observa derrame pleural ni neumotórax. Corazón de tamaño normal. No se observa derrame pericárdico. Hernia hiatal.
Impresión: Hernia hiatal. Resto del examen sin hallazgos de significado patológico.